Tomografía computada de tórax
Descripción de hallazgos: Leve aumento del derrame pleural bilateral, siendo leve a derecha y moderado a izquierda, sin signos de organización. No se observa neumotórax. Calcificación pleural basal izquierda. Grandes vasos mediastínicos permeables. Placas de ateroma parietales calcificadas aórticas. Corazón aumentado de tamaño por aumento las aurículas, especialmente la aurícula izquierda. Calcificaciones coronarias. No se observa derrame pericárdico. Sonda enteral avanzada a abdomen. No se observa adenopatías. Catéter epicutáneo izquierdo con extremo en vena cava superior. Sin lesiones óseas de carácter agresivo. Pequeños nódulos hipodensos tiroideos. Atelectasias parciales de los lóbulos inferiores.